TC de tórax
Hallazgos: Arbol tráqueo bronquial principal permeable. Insuflación pulmonar adecuada. Nódulo calcificado de 5 mm. de diámetro en el segmento apical del lóbulo superior derecho. Dos nódulos calcificados de 4 mm. de diámetro en el segmento basal posterior del lóbulo inferior derecho. Imágenes lineales de aspecto cicatricial en el segmento superior del lóbulo inferior izquierdo. Ganglio calcificado paratraqueal derecho de 2 cm. de diámetro. En el hilio derecho y en la región subcarinal se observa otros linfonodos calcificados de menor tamaño. Grandes vasos mediastínicos sin alteraciones. Cámaras cardíacas de tamaño normal. No se observa derrame pleural. No se observa derrame pericárdico.
Impresión diagnóstica: Granulomas pulmonares calcificados y adenopatías mediastínicas calcificadas. Estos hallazgos pueden corresponder a secuelas de TBC.